Tomografía computada de tórax

Hallazgos:
Flap de disección en aorta ascendente que se extiende desde la raíz de la aorta a nivel del seno no coronario hasta el cayado, previo a la emergencia del tronco arterial braquiocefálico. La aorta ascendente alcanza un diámetro máximo de 66 mm. El origen de las arterias coronarias se encuentra permeable. Extensas placas de ateroma parcialmente calcificadas en aorta y ramas principales. Troncos supraaórticos permeables. Tronco celíaco, arteria mesentérica superior y arterias renales permeables en su origen. El tronco de la arteria pulmonar mide 30 mm. Corazón aumentado de tamaño, con crecimiento biauricular. Calcificaciones en arterias coronarias. Calcificaciones en el plano valvular mitral y aórtico. No se observa linfonodos mediastínicos mayores de 10 mm. Vía aérea principal permeable. No se observa imagen de condensación. Leve engrosamiento septal en lóbulos inferiores. No se observa derrame pleural ni neumotórax. Hígado disminuido de tamaño y de contornos nodulares. Imagenes quísticas renales bilaterales de hasta 16 mm y pancreáticas en cabeza y cola de hasta 14 mm.

Impresión:
Disección aórtica tipo A. Aneurisma de aorta ascendente. Extensa ateromatosis cálcica aórtica, de troncos principales y de arterias coronarias. Signos de valvulopatía mitral y aórtica. Cardiomegalia y engrosamiento septal que pueden indicar algún grado de congestión pulmonar. Signos de daño hepático crónico. Quistes pancreáticos de naturaleza indeterminada.